Tomografía computada de tórax
Hallazgos: Aorta torácica de calibre y trayecto conservados en todos sus segmentos. No se observan flaps de disección, hematomas intramurales o sangrado activo. Tronco de la arteria pulmonar de 28 mm de diámetro. Corazón de tamaño normal. Linfonodos mediastínicos de tamaño normal. Superficies pleurales y pericardio sin alteraciones. Árbol traqueo-bronquial principal permeable. No se observan imágenes de condensación ni nódulos sospechosos. Nódulo calcificado de 2 mm en el segmento lateral del lóbulo medio, benigno. Tenues opacidades reticulares subpleurales en ambas bases, inespecíficas, pueden ser hipoventilatorias. Esqueleto torácico sin lesiones.
Impresión: Examen sin evidencias de síndrome aórtico agudo.